Informe de TC de tórax

Hallazgos:
Tráquea y bronquios principales permeables. No se identifican imágenes de condensación ni nódulos pulmonares sospechosos. Grandes vasos mediastínicos de calibre y trayecto conservados. Aorta torácica de calibre normal, con diámetro máximo de 38 mm. En particular no se identifican placas ateromatosas en aorta ascendente. Leve cantidad de placas cálcicas en arco y porción descendente de la aorta. Troncos supraaórticos de configuración habitual, con pequeñas placas calcificadas en origen de la arteria subclavia izquierda y del tronco braquiocefálico. Superficies pleurales y pericardio sin alteraciones. Corazón de tamaño conservado. Extensas calcificaciones en vasos coronarios. No se identifican linfonodos mediastínicos mayores de 10 mm. Esqueleto torácico sin lesiones de aspecto destructivo ni infiltrativo evidentes.

Impresión:
Leve ateromatosis aórtica y de vasos supraaórticos, no identificando placas cálcicas en aorta ascendente. Enfermedad ateromatosa de vasos coronarios.